INFORME DE TC DE TÓRAX
DESCRIPCIÓN DE HALLAZGOS: Examen técnicamente adecuado, con buena opacificación de la arteria pulmonar y sus ramas. No se observan defectos de llene en el árbol arterial pulmonar compatibles con trombos. Tronco de la arteria pulmonar levemente aumentada de calibre, mide 32 mm de diámetro. Cardiomegalia global. Grandes vasos mediastínicos sin alteraciones, placas de ateroma calcificados del arco aórtico y de la aorta descendente. Catéter en yugular derecho con extremo distal en vena cava superior. No se observan linfonodos mediastínicos aumentados de tamaño. Derrame pleural de leve cuantía a izquierda. Hemotórax de moderada - severa cuantía a derecha, que produce gran efecto de masa, si extravasación evidente del medio de contraste. Impresiona continuarse con hematoma de la pared tòràcica derecha. Pericardio sin alteraciones. Árbol traqueo-bronquial principal permeable. Tubo orotraqueal descendido, a 14 mm de la carina. No se observan imágenes de condensación ni nódulos sospechosos. Atelectasias pasivas con compromiso así completo del lóbulo inferior derecho y parcial del lóbulo medio y basal izquierdo. Esqueleto torácico sin lesiones de aspecto agresivo. Múltiples focos de eclerosis en cuerpos vertebrales y aspecto posterior del tercer arco costal. Contenido denso en el fondo gástrico, sin variaciones en su densidad en adquisiciones tardías. Nódulo denso posiblemente quístico del riñòn izquierdo.
IMPRESIÓN: Examen sin evidencias de tromboembolismo pulmonar. Hemotórax derecho de moderada - severa cuantía, sin extravasación de contraste. Leve derrame pleural izquierdo. Atelectasias pasivas bilaterales. Cardiomegalia. NOTA: Se avisa telefónicamente por tubo orotraqueal descendido.